Descripción de hallazgos: Tráquea y bronquios principales permeables. No observo nódulos ni masas pulmonares. No observo áreas de condensación. No hay signos de derrame pleural. Aorta y arteria pulmonar de calibre normal. Hay calcificaciones finas en las paredes de la aorta. No observo adenopatías mediastínicas. La región paratraqueal superior derecha se observa una masa irregular, de 3,3 cm de diámetro, correspondiente a un nódulo tiroideo sólido con extensión intra torácica. Esófago torácico de características normales.
Impresión: Sin evidencias de extensión intra torácica de su enfermedad de base. Nódulo del lóbulo tiroideo derecho, sólido, con extensión intra torácica.